Descripción de hallazgos:
Tráquea y bronquios principales permeables, de calibre normal, con algunas secreciones en el lumen de la tráquea. No se observa focos de condensación. Pequeño nódulo en segmento basal lateral del lóbulo inferior derecho de 4 mm (imagen 224). No se observa otros nódulos. No se observa adenopatías mediastínicas. Pequeño linfonodo de 4 mm paracardiaco derecho. Superficies pleurales y pericárdicas sin alteraciones. Corazón de tamaño normal. Grandes vasos mediastínicos de trayecto y calibre normales. Esqueleto torácico sin lesiones destructivas. Espondilosis multisegmentaria dorsal alta. Signos sugerentes de osteocondrosis. Pequeños focos escleróticos en arcos costales izquierdos, posiblemente focos de enostosis. Catéter de reservorio en región pectoral derecha, con extremo distal en vena cava superior.

Impresión diagnóstica:
Pequeño nódulo del lóbulo inferior derecho, de naturaleza indeterminada.